TC de tórax
Hallazgos: Árbol tráqueo-bronquial principal permeable. Pulmones bien insuflados, sin focos de condensación. En el lóbulo inferior izquierdo se evidencian algunas opacidades lineales y en vidrio esmerilado. En el segmento basal lateral de este lobulo se observa un nódulo de 6mm No se observa derrame pleural. No se observa linfonodos mediastínicos aumentados de tamaño. Grandes vasos mediastínicos de trayecto y calibre normal. Se observan algunas placas de ateroma calcificadas en arteria aorta y coronarias. Corazón de tamaño normal.
Impresión diagnóstica: Hallazgos descritos en lóbulo inferior izquierdo pueden estar en el contexto de neumonia en resolución. Nódulo pulmonar de naturaleza indeterminada en el lobulo inferior izquierdo. Ateromatosis cálcica aortica y coronaria